Tomografía computada de tórax

Descripción de hallazgos:
Vía aérea principal permeable. No se observa focos de condensación ni nódulos pulmonares mayores de 5 mm. No se observa derrame pleural. Grandes vasos mediastínicos permeables y de calibre normal. El tronco de la arteria pulmonar mide 25 mm. Corazón de tamaño normal. No se observa derrame pericárdico. Linfonodos hiliares y mediastínicos de tamaño normal. Esqueleto torácico sin lesiones infiltrativas.

Impresión:
Sin evidencias de diseminación secundaria.